Tomografía computada de tórax

Hallazgos:
Se obtiene contraste adecuado de la arteria pulmonar y sus ramas. Tronco de la arteria pulmonar de calibre normal. No se observa imagen sugerente de trombo. No se observa focos de condensación pulmonar. No se observa derrame pleural. Árbol tráqueo-bronquial principal permeable. Grandes vasos mediastínicos de trayecto y calibre normal. Aumento de tamaño del lobulo tiroideo derecho el que se extiende a mediastino superior en situación paratraqueal. Presenta una imagen hipodensa nodular en su espesor. No se observa linfonodos mediastínicos aumentados de tamaño. Corazón de tamaño normal. Neumoperitoneo.

Impresión diagnóstica:
Examen negativo para tromboembolia pulmonar. Bocio intratorácico.